Informe de TC de tórax
Hallazgos: Tráquea y bronquios principales permeables. Opacidades en vidrio esmerilado y reticulo intralobulillarar periférico de predominio basal, asociado a escasas bronquiolectasias por tracción que indican desarrollo de fibrosis. No se observa panal. Nódulo pulmonar de aspecto sólido de 4 mm. en segmento anterior del lóbulo superior derecho. No se observa derrame pleural. Grandes vasos mediastínicos de trayecto y diámetro normal. La arteria pulmonar mide 26 mm. de diámetro. Calcificaciones parietales aórticas. Corazón de tamaño normal. Pericardio sin alteraciones. Linfonodos mediastínicos normales. Se observa linfonodo hiliar derecho de 8 mm. de diámetro.
Impresión diagnóstica: Signos de enfermedad pulmonar intersticial difusa, con escasos elementos de fibrosis. Por la ausencia de panal, puede corresponder a NSIP fibrosa o patrón atípico de UIP. Nódulo pulmonar sólido en lóbulo superior derecho de naturaleza indeterminada. Calcificaciones parietales aórticas.